TC DE TÓRAX

HALLAZGOS:
Tráquea y bronquios principales permeables. Parénquimas pulmonares bien expandidos, sin imágenes de condensación, nódulos ni evidencias de compromiso intersticial. En el mediastino posterior, adyacente al cuarto cuerpo vertebral dorsal, se ve una lesión marcadamente hipodensa, de 15 mm, que determina discreta impronta sobre la cortical vertebral subyacente, sin destruirla. No observo invasión de tejido adiposo adyacente. No hay adenopatías mediastínicas. El corazón y los grandes vasos son de calibre y trayecto normales. Las imágenes del abdomen superior destaca esteatosis hepática difusa.

IMPRESIÓN DIAGNÓSTICA:
Pequeña lesión hipodensa del mediastino posterior no agresiva, probablemente de origen neurogénico.